Tomografía computada de tórax

Hallazgos:
Árbol traqueo-bronquial principal permeable. No se observa foco de condensación ni nódulos sospechosos. Múltiples calcificaciones dendritiformes que predomina en los lóbulos inferiores, mayor a derecha, inespecíficas. Opacidades en vidrio esmerilado parcheados, periféricos, mayor en segmentos posterior del lóbulo superior derecho y en la língula. Enfisema paraseptal confluente bilateral, mayor en los lóbulos superiores y con algunas bullas, la mayor de hasta 46 mm a derecha. Moderado enfisema centrolobulillar. No se observa derrame pleural. Corazón de tamaño normal. Superficie pericárdica sin alteraciones Grandes vasos mediastínicos de trayecto y calibre conservados. Múltiples placas de ateroma calcificadas aórticas, vasos supra aórticos y coronarios. No se observan linfonodos mediastínicos aumentados de tamaño. Esqueleto torácico sin evidencia lesión destructiva. Nódulo tiroideo izquierdo de 9 mm.

Impresión diagnóstica:
Opacidades en vidrio esmerilado parcheados, periféricos según lo descrito, que puede corresponder a enfermedad inflamatoria- infecciosa o que pueden estar en contexto de distorsión de la arquitectura pulmonar. Probabilidad intermedia de COVID 19. Enfisema paraseptal confluente bilateral, con algunas bullas según lo descrito. Moderado enfisema centrolobulillar. Ateromatosis aórtica, vasos supraaórticos y coronarios. Nódulo tiroideo.